INFORME DE TC DE TÓRAX

HALLAZGOS:
Masa retroperitoneal en estudio, insuficiencia renal aguda, descartar diseminación torácica. Hallazgos. Vía aérea principal permeable. No se observa focos de condensación. Imágenes de vidrio esmerilado peribroncovascular y periférico en lóbulos inferiores, asociado a mínima dilatación bronquiolar, sin panal. No se observa nódulos pulmonares ni derrame pleural. Grandes vasos mediastínicos de calibre conservado. Calcificaciones parietales en aorta descendente. Corazón de tamaño normal. Leve derrame pericárdico. Adenopatías cervicales inferiores, supraclaviculares, axilares, retropectorales, mediastínicas bilaterales y en cadenas mamarias internas, que alcanzan hasta un 39 mm en la región axilar derecha. Tejido con densidad partes blandas de aproximadamente 28 x 15 mm extrapleural intercostal y paravertebral dorsal inferior derecha. 6611683,2 Leve aumento de tamaño de la glándula tiroides. Dilatación por contenido líquido del esófago distal. Sin lesiones óseas de carácter agresivo.

IMPRESIÓN:
Adenopatías multicompartimentales y tejido con densidad de partes blandas extrapleural basal derecho, según lo descrito, pudieran estar en contexto de un síndrome linfoproliferativo. Opacidades en vidrio esmerilado bibasales, pudieran ser de origen inflamatorio. Se sugiere controlar. Leve derrame pericárdico. Ateromatosis aórtica.